Informe de TC de tórax
Hallazgos: Árbol tráqueo-bronquial principal permeable. Atelectasia parcial del lóbulo superior derecho, con bronquiectasias cilíndricas y quísticas, las cuales presentan algunas impactaciones mucosas y broncolitos. Se observan también bronquiectasias varicosas en lóbulo medio, el cual presente una atelectasia completa y algunas bronquiectasias en el lóbulo inferior derecho. Opacidades centrolobulillares mal definidas en lóbulo superior e inferior derecho. No se observan focos de condensación ni nódulos pulmonares sospechosos. No se observa derrame pleural. Corazón de tamaño normal. Pericardio sin alteraciones. Significativa disminución de calibre de la rama de la arteria pulmonar para los lóbulos superior derecho y medio, los cuales reciben aporte arterial sistémico desde una rama bronquial que nace en el arco aórtico distal y en una rama de la arteria mamaria interna derecha. Placas de ateroma en aorta descendente. No se identifica linfonodos mediastínicos mayores a 10 mm en su diámetro menor. No se identifica lesiones traumáticas ni destructivas en el esqueleto óseo torácico. Espondilosis dorsal multisegmentaria. Nódulo hepático calcificado en los segmentos VII - VIII, de 44 x 60 mm. Aumento relativo del lóbulo hepático derecho y escasa representación del lóbulo hepático izquierdo, sin lograr identificarse la rama portal izquierda.
Impresión: Bronquiectasias derechas, atelectasia completa del lóbulo medio y atelectasia parcial del lóbulo superior derecho, de aspecto secuelar, con presencia de circulación colateral sistémica, según lo descrito. Nódulo hepático calcificado, compatible con quiste hidatídico.